Informe de TC de tórax
Hallazgos: Tráquea y bronquios principales de configuración normal. Zonas de enfisema paraseptal basal derecho, asociado a densidades lineales en patrón reticular intralobulillar y vidrio esmerilado distribuido a nivel subpleural en ambos campos pulmonares. No se identifican masas pulmonares. No hay signos de derrame pleural ni neumotórax. Aorta torácica, arteria pulmonar y troncos arteriales supraaórticos permeables y de calibres conservados. Pequeño linfonodo de 6 mm en su eje menor pretraqueal. No se identifican linfoadenopatías.
Impresión: Examen sin evidencias de diseminación intratorácica de patología de base. Signos de enfermedad pulmonar intersticial sin patrón de Neumonia Intersticial Usual. En el diagnóstico diferencial considerar una Neumonia Intersticial no específica, neumonia intersticial descamativa y alveolitis extrínseca.